Tomografía computada de tórax

Hallazgos:
Examen técnicamente adecuado, con buena opacificación de la arteria pulmonar y sus ramas. Defecto de llene en el árbol arterial pulmonar en forma bilateral y multisegmentaria, sin compromiso del tronco de la arteria pulmonar ni de los segmentos proximales de la arteria pulmonar derecha e izquierda. Tronco de la arteria pulmonar de 22 mm de diámetro, de calibre normal. Cámaras cardiacas de tamaño conservado, con relación VD/VI < 1. Grandes vasos mediastínicos de calibre y trayecto normales, con placas de ateromas en el arco aórtico, en el origen de los vasos supraaórticos y en las arterias coronarias. No se observan linfonodos mediastínicos aumentados de tamaño. Mínimo derrame pleural bilateral. No se identifica derrame percárdico. Árbol traqueo-bronquial principal permeable. No se observan focos de condensación ni nódulos pulmonares de carácter sospechoso. Atelectasias subsegmentarias en ambos lóbulos inferiores, que comprometen predominantemente a los segmentos dependientes. Esqueleto torácico sin lesiones traumáticas ni infiltrativas evidentes. Ascenso de la unión esofagogástrica hacia el tórax, conformando una hernia hiatal.

Impresión:
Examen compatible con tromboembolismo pulmonar bilateral y multisegmentario, sin signos de sobrecarga ventricular derecha. Ateromatosis aorto-coronaria. Mínimo derrame pleural bilateral. Hernia hiatal.